Hallazgos: Árbol tráqueo-bronquial principal permeable, con algunas secreciones a nivel de tráquea y bronquios principales, de escasa cuantía. Pequeño traqueocele en el aspecto póstero-lateral derecho de la tráquea. Atelectasia y bronquiectasias quísticas predominantemente de lóbulo medio, língula y bronquio para el segmento anteromedial del lóbulo inferior izquierdo. En la língula y lóbulo inferior izquierdo se observan bandas atelectásicas y focos de relleno alveolar, que pudieran estar en contexto compromiso infeccioso sobreagregado. Extenso engrosamiento intersticial con un patrón reticular grueso y quistes de pared reconocible, algunos con morfología irregular, que afectan predominantemente a ambos lóbulos superiores, lóbulo medio y segmentos superiores de ambos lóbulos inferiores, destacando respeto de los recesos costofrénicos. Enfisema de predominio de lóbulos superiores. Corazón de tamaño normal. Pericardio sin alteraciones. No se observa derrame pleural. El tronco de la arteria pulmonar mide 33 mm. El resto de los grandes vasos mediastínicos es de calibre y trayecto normales. Catéter venoso central derecho con extremo distal insinuado en la vena cava inferior. Linfonodos mediastínicos algo más prominentes en relación a los grupos pre-vascular y para-traqueal derecho, de hasta 8 mm. Nódulo mamario derecho de 17 mm. Fracturas costales de aspecto antiguo, bilaterales. Fracturas por aplastamiento cuerpos vertebrales dorsales y lumbares, en T12 con leve retropulsión del muro posterior. Disminución del grosor parenquimatoso de ambos riñones.
Impresión: Enfisema pumonar. Quistes de morfología iiregular de predominio superior que sugiere secuelas de una Histiocitosis de células de Langerhans Atelectasia y bronquiectasias quísticas bilaterales. Escasos focos de relleno alveolar izquierda inespecíficos, que pueden corresponder a un compromiso infeccioso. Aumento de calibre del tronco de la arteria pulmonar sugerente de Hipertensión pulmonar. Nódulo de mama derecha. Fracturas vertebrales por aplastamiento.